Descripción de hallazgos:
Vía aérea principal permeable. No se observa focos de condensación ni nódulos mayores de 5 mm. Banda atelectásica en el lóbulo inferior izquierdo, sin cambios. No se observa derrame pleural. Grandes vasos mediastínicos permeables y de calibre normal. Corazón de tamaño normal. No se observa adenopatías mediastínicas, hiliares ni axilares. Esqueleto torácico sin lesiones infiltrativas.

Impresión:
Sin evidencias de diseminación secundaria.